Tomografía computada de tórax
Hallazgos: Árbol tráqueo-bronquial principal permeable. Grandes vasos mediastínicos de trayecto y calibre normales, con placas de ateroma calcificadas aórticas y de ramas supraaórticas. Enfisema paraseptal el lóbulos superiores, con gran bula apical derecha de 77 mm. Opacidades reticulares y en vidrio esmerilado pulmonares bilaterales de predominio basal y periférico, asociadas a bronquiectasias y bronquiolectasias por tracción en los lóbulos inferiores, especialmente a izquierda de distribución parcheada. No se observan áreas categóricas de panalización. No se observa derrame pleural ni neumotórax. Linfonodo mediastínicos levemente aumentados de tamaño. Corazón de tamaño normal. Placas de ateroma calcificadas en arterias coronarias. Quiste renal izquierdo de 25 mm.
Impresión: Enfisema pulmonar con bulas apicales. Signos de enfermedad pulmonar difusa con elementos de fibrosis, sin características típicas de UIP. Linfonodos mediastínicos levemente aumentados de tamaño de aspecto reactivo. Ateromatosis cálcica de arota, troncos supraaórticos y arterias coronarias.